Hallazgos: Árbol traqueo-bronquial principal permeable. Pulmones adecuadamente insuflados, sin imágenes de condensación ni nódulos. Pequeñas opacidades lineales en el segmento basal anterior del LID, de aspecto cicatricial, sin cambios respecto a estudios previos. Superficies pleurales y pericardio sin alteraciones. Corazón de tamaño normal. Grandes vasos mediastínicos de trayecto y calibre normales. Tejido tímico presente en mediastino anterior, sin cambios. No se observan linfonodos mediastínicos aumentados de tamaño. Esqueleto torácico sin lesiones infiltrativas.
Impresión: Examen sin evidencias de diseminación torácica.